Tomografía computada de tórax
Descripción de hallazgos: Examen técnicamente adecuado, con buena opacificación de la arteria pulmonar y sus ramas. Se observa defecto de llene central de ambas arterias pulmonares, con extensión a múltiples ramas de los segmentos pulmonares. Tronco de la arteria pulmonar de 43 mm de diámetro. Aumento del tamaño cardíaco dependiente principalmente de las aurículas y alteración de la relación del VD/VI la que es mayor a 1. Lo anterior se asocia a rectificación del septo interventricular y reflujo del medio de contraste a vena cava inferior y venas suprahepáticas. Dilatación aneurismática de la aorta ascendente. Resto de los segmentos de la aorta de calibre conservado. Ateromatosis aórtica del arco aórtico y aorta descendente. No se observan linfonodos mediastínicos aumentados de tamaño. Superficies pleurales y pericardio sin alteraciones. Árbol traqueo-bronquial principal permeable. Pulmones hipoinsuflados, áreas de vidrio esmerilado. Atelectasia basal izquierda Esqueleto torácico sin lesiones traumáticas ni infiltrativas evidentes.
Impresión diagnóstica: Hallazgos compatibles con TEP masivo, con signos de sobrecarga ventricular derecha. Aumento de tamaño cardíaco, de predominio de ambas aurículas, con reflujo del medio de contraste a vena cava inferior y venas suprahepáticas. Dilatación aneurismática de aorta ascendente. Atelectasia basal izquierda. Se avisa a Dr. [NOMBRE] de TEP masivo a las 0:10 horas.